Hallazgos: Vía aérea central permeable. Opacidades irregulares subpleurales de predominio basal, y que se resuelve al adquirir en prono, hipo ventilatorias. Mínima fibrosis posicional en relación a osteofitos vertebrales dorsales en lóbulo inferior izquierdo. No observo lesiones óseas destructivas. Corazón y vasos mediastínicos de calibre y trayecto normal, no hay adenopatías mediastínicas. Superficies pleurales, pericardio sin alteraciones.
Impresión: Sin evidencia de diseminación torácica.